HALLAZGOS: Arteria pulmonar y sus ramas lobares permeables, de calibre y trayecto conservados. Se observa un pequeño defecto de llene en la rama para el segmento anterior del lóbulo superior izquierdo. No se observan otras imágenes endoluminales sugerentes de trombosis. El tronco de la arteria pulmonar mide 26mm y la relación ventrículo derecho/ventrículo izquierdo es menor a 1. Aorta de trayecto y calibre normales, con calcifiaciones parietales no estenoticas. Cavidades cardíacas de características habituales. No observo linfonodos mediastinicos aumentados de tamaño. Tráquea y bronquios principales permeables. Condensación atelectásica bibasal, con derrame pleural bilateral. Se observan algunos quistes bilaterales que no se logran caracterizar por artefacto de movimiento. Corazón aumentado de tamaño. Calcificación de arteria coronaria izquierda. En cortes abdominales altos, se observa líquido perihepático.
IMPRESIÓN: Pequeño defecto de llene compatible tromboembolismo pulmonar en arteria para el segmento anterior del lóbulo superior izquierdo. Derrame pleural bilateral leve, con condensación posiblemente atelectasica segmentaria bibasal. Cardiomegalia. Ateromatosis calcica de aorta toracica. Ascitis.